TC de tórax

Hallazgos:
Examen limitado por artefacto de movimiento respiratorio y adquisición en espiración. Vía aérea principal permeable. No se observa focos de condensación ni derrame pleural. Múltiples nódulos pulmonares sólidos bilaterales, de distribución al azar, que varían entre 2 y 27 mm, este último ubicado en el segmento basal posterior del lóbulo inferior izquierdo. Mínimo enfisema paraseptal en lóbulos superiores. Grandes vasos mediastínicos de trayecto y calibre conservados. Calcificaciones parietales aórticas y en troncos supraaórticos. Corazón de tamaño normal. Calcificaciones coronarias. Linfonodos mediastínicos de tamaño normal. Pequeños linfonodos hiliares bilaterales de hasta 6 mm. Hernia hiatal por deslizamiento. Esqueleto torácico sin lesiones destructivas.

Impresión diagnóstica:
Nódulos pulmonares bilaterales compatibles con implantes secundarios. Mínimo enfisema pulmonar. Ateromatosis cálcica aortocoronaria y de troncos supraaórticos.